TC de tórax
Hallazgos: Examen técnicamente adecuado, con buena opacificación de la arteria pulmonar y sus ramas. No se observan defectos de llene en el árbol arterial pulmonar compatibles con trombos. Tronco de la arteria pulmonar de 30 mm de diámetro. Ramas intrapulmonares tortuosas. Se observa marcada cardiomegalia, con crecimiento severo de ambas aurículas, y ventrículo de tamaño en límites normales. Relación VD/VI < 1. Se observa reflujo de medio de contraste a hígado (grado 2) Marcapaso en región pectoral izquierda con electrodos en aurícula y ventrículo derecho Aorta de trayecto y calibre normales. Ateromatosis en arco aortico No se observan linfonodos mediastínicos aumentados de tamaño. Superficies pleurales y pericardio sin alteraciones. No hay calcificación pericárdica. Árbol traqueo-bronquial principal permeable. Pulmones adecuadamente insuflados, sin imágenes de condensación ni nódulos mayores de 4 mm Leve bocio Esqueleto torácico con cambios degenerativos. Sin lesiones traumáticas ni infiltrativas evidentes. Signos de daño hepático cronico
Impresión diagnóstica: Examen sin evidencias de tromboembolismo pulmonar, agudo ni crónico. Corazón aumentado de tamaño a expensas de aurículas, signos de insuficiencia tricuspídea Signos de hipertensión pulmonar Ateromatosis aortica